Tomografía computada de tórax

Descripción de hallazgos:
Vía aérea central permeable. Extensas opacidades en vidrio esmerilado de distribución predominantemente periférica que compromete todos los lóbulos pulmonares, algunos asociados a engrosamiento septal en lóbulos inferiores. Bandas atelectásicas bibasales. Leve enfisema paraseptal. Nódulos calcificados subpleurales derechos benignos. Banda parenquimatosa algo nodular en el segmento apicoposterior en LSI, de aspecto cicatricial. Superficies pleurales y pericardio sin alteraciones. Corazón de tamaño normal. Grandes vasos mediastínicos de trayecto y calibre normal. Placas de ateroma cálcicas en aorta y origen de subclavia izquierda. No se observa adenopatías mayores de 10 mm. Algunos linfonodos calcificados. Disminución de la densidad hepática. Esqueleto torácico sin lesiones de aspecto agresivo.

Impresión:
Hallazgos altamente sugerentes de neumonía por COVID-19. Leve enfisema pulmonar. Ateromatosis aórtica y de troncos supraaórticos. Esteatosis hepática.